TOMOGRAFÍA COMPUTADA DE TÓRAX
HALLAZGOS: Árbol tráqueo bronquial principal, permeable. Fenómenos hipo-ventilatorios en ambas bases pulmonares, en el aspecto posterior. Escasas densidades centrolobulillares en segmento posterior del LSD. No identifico neumotórax ni derrame pleural. Corazón levemente aumentado de tamaño en forma difusa. No se identifica derrame pericárdico. Linfonodos mediastínicos dentro de limites normales. Aorta de trayecto y calibre habitual, con placas de ateroma cálcico en sus paredes. Imagen quística de 10 mm en la língula. Espondilosis dorsal.
IMPRESIÓN DIAGNÓSTICA: Leve cardiomegalia. Escasas densidades centrolobulillares en LSD, pueden corresponder a impactación mucosa.